Tomografía computada de tórax

Descripción de hallazgos:
Tubo traqueal insinuado en el bronquio fuente derecho. Bronquios segmentarios y lobares permeables. Condensación en el segmento posterior del lóbulo superior derecho. Pequeños focos en vidrio esmerilado de distribución peribronquial y periférica en el lóbulo superior izquierdo. Leve derrame pleural bilateral. Condensación en ambos lóbulos inferiores, mayor a derecha. Disminución de volumen del lóbulo inferior y lóbulo medio en relación a ascenso del hemidiafragma de este mismo lado. Grandes vasos de configuración y calibre normal. Ateromatosis aórtica. Corazón de tamaño normal. Linfonodos mediastínicos hiliares aumentados de tamaño más probablemente reactivos.

Impresión:
Tubo traqueal insinuado en bronquio fuente derecho. Derrame pleural y condensación de aspecto atelectásico en lóbulos inferiores. Condensación en lóbulos superiores y opacidades en vidrio esmerilado que pueden estar en el contexto de un proceso infeccioso. Ateromatosis aórtica.